Informe de TC de tórax

Hallazgos:
Árbol tráqueo-bronquial principal permeable. Signos de lobectomia superior derecha. Grandes vasos mediastínicos de trayecto y calibre normal. Ateromatosis cálcica de aorta y arterias coronarias. Persisten los múltiples quistes pulmonares bilaterales de hasta 2,5 cm., conformando áreas de panalizacion que reemplazan gran parte del parenquima de los lóbulos inferiores. Con algunas bronquiectasias por tracción. Hay compromiso peribroncovascular en los lóbulos superiores. Sin cambios significativos con respeto a estudio previo. Disminución de la atenuación del parenquima del lóbulo medio, posiblemente hiperinsuflacion compensatoria. No se observan áreas de condensación. No se observa derrame pleural. Se observan adenopatías mediastínicas de hasta 21mm subcarinales. Corazón de tamaño normal. En segmentos visibles del abdomen se identifican al menos 3 lesiones renales de aspecto quísticas la mayor de 7cm en polo superior del riñón izquierdo.

Impresión diagnóstica:
Control de enfermedad pulmonar difusa quística, con elementos de fibrosis, con características inconsistentes con UIP (compromiso peribroncovascular), sin cambios significativos con respecto a estudio previo. Adenopatías mediastínicas. Ateromatosis aórtica y de arterias coronarias. Lesiones de aspecto quístico renales, estables.